Informe de TC de tórax
Descripción de hallazgos: Tráquea y bronquios principales permeables. Escasos focos de opacidades en vidrio esmerilado bilaterales y engrosamiento intersticial axial, de marcada menor extensiòn y severidad que en examen previo. Numerosos nódulos de distribución al azar bilaterales de hasta 10 mm , de menor cuantía y tamaño que en evalauaciòn anterior. En el primer examen se identifican al menos tres nodulos pulmonares mayores de 10 mm. Uno en el segmento anterior del LSD de 13 mm actualmente mide 8 mm, otro del segmento basal anteromedial del LII de 14 mm actualmente mide 9 mm, y finalmente uno del segmento basal posterior del LID de 18 mm actualmente no es visible Engrosamiento septal bilateral aislado. Derrame pleural bilateral de predominio a derecha, de menor cantidad. Aorta y arteria pulmonar de trayecto y calibre normales. Disminución de calibre del tronco venoso braquiocefalico izquierdo, con abundante circulación colateral . No se observa linfonodos mediastínicos aumentados de tamaño. Corazón de tamaño normal . Nódulo sólido de 24 mm en region preesternal de contornos definidos y que no compremete cortical de esternòn (en control previo media 33 mm). Lesiones osteoblásticas en el esternón y cuerpos vertebrales dorsales.
Impresión: Los hallazgos descritos de compromiso metastásico pulmonar y linfangitis carcinomatosa y masa de partes blandas pre-esternal muestran remisiòn significativa en severidad y extensión.. Lesiones osteoblásticas esternales y vertebrales dorsales. Derrame pleural bilateral moderado.